Hallazgos: Se logra adecuado contraste a nivel de arteria pulmonar y ramas segmentarias. No se observan defectos de llene sugerentes de trombos. Arteria pulmonar a nivel de la bifurcación de calibre normal, mide 26 mm de diámetro. Cámaras cardiacas de tamaño normal, sin desviación de septo y con relación VD/VI menor a 1. Grandes vasos mediastínicos de trayecto y calibre normal. Árbol tráqueo-bronquial principal permeable. Pulmones bien insuflados, sin imágenes de condensación. Nódulo de 8 mm con calcificación excéntrico, en segmento basal posterior del LID. Bronquiectasias en lóbulo medio y segmentos basales del LID, asociadas a opacidades reticulares y algunas lineas irregulares como elementos de fibrosis. No se observa panalización. No se observa derrame pleural. No se observa linfonodos mediastínicos aumentados de tamaño. Tenue calcificación en el interior de la vesícula compatible con litiasis.
Impresión: Examen negativo para tromboembolismo pulmonar. Nódulo pulmonar derecho, de naturaleza indeterminada. Bronquiectasias derechas, asociadas a leves signos de fibrosis.